TC de tórax
Hallazgos: Árbol traqueobronquial principal permeable. Persisten múltiples focos de relleno alveolar con mayor compromiso de los segmentos basales y menor compromiso de los segmentos superiores de ambos lóbulos inferiores. Los focos del LSD persisten de leve menor tamaño. Han aparecido áreas de atenuación en vidrio esmerilado en língula, segmento ápico posterior del LSI y un foco de relleno alveolar peribroncovascular en el segmento superior del LII. Ha desaparecido el derrame pleural bilateral. Derrame pericárdico leve, de menor cuantía que en examen previo. Principales vasos mediastínicos de calibre y trayecto normales. Ateromatosis cálcica aórtica. Catéter subclavio derecho con extremo distal en vena cava superior. Corazón de tamaño normal. Calcificaciones coronarias. Linfonodos mediastínicos levemente aumentados de tamaño. Nódulo tiroídeo izquierdo sin cambios. Esqueleto torácico sin lesiones traumáticas ni infiltrativas evidentes. Sonda enteral con extremo distal en antro gástrico.
Impresión: Persistencia de las imágenes de relleno alveolar multifocales, con mayor compromiso en segmentos basales de ambos LI, disminución de tamaño de otros focos y aparición de vidrio esmerilado en LSI. Derrame pericárdico de menor cuantía que en examen previo. Ateromatosis aorto-coronaria y de vasos supra-aórticos.